Informe de TC de tórax

Hallazgos:
Vía aérea principal permeable. Divertículo traqueal posterolateral derecho. Discreta dilatación bronquial cilíndrica bibasal. No se observa focos de condensación ni nódulos pulmonares. Pequeña calcificación del lóbulo inferior derecho, benigna. Reservorio subcutáneo pectoral derecho, con extremo de catéter en aurícula derecha. No se observa derrame pleural. Grandes vasos mediastínicos de calibre de conservado. Placas de ateroma calcificadas y no calcificadas parietales aórticas y en el origen de los troncos supraaórticos. Corazón de tamaño normal. No se observa derrame pericárdico. Tampoco adenopatías. Sin lesiones óseas de aspecto agresivo. Pequeño nódulo tiroideo izquierdo.

Impresión:
Sin evidencia diseminación torácica. Ateromatosis aórtica.